Tomografía computada de tórax

Descripción de hallazgos:
Árbol traqueobronquial principal permeable. Leve engrosamiento difuso de las paredes bronquiales. Parénquima pulmonar sin imágenes de condensación ni nódulos sospechosos. Mínimo enfisema paraseptal. Superficies pleurales y pericardio sin alteraciones. Corazón de tamaño normal. Es coronarias. Grandes vasos mediastínicos de trayecto y calibre normales. Algunas placas de ateroma calcificado en el arco aórtico. No se observa linfonodos mediastínicos aumentados de tamaño. No se aprecia lesiones óseas traumáticas ni destructivas. Leves cambios degenerativos de la columna vertebral dorsal.

Impresión:
Mínimo enfisema pulmonar. Ateromatosis aortocoronaria.